Informe de TC de tórax
Descripción de hallazgos: Árbol traqueo-bronquial principal permeable. Secreción bronquial en el bronquios lingular y del lóbulo medio. Pulmones sin imágenes de condensación. Atelectasias subsegmentarias basales izquierdas y en la língula. Nódulo sólido cisural izquierdo, calcificado en forma difusa de hasta 5 mm de diámetro, benigno (imagen 50) Superficies pleurales y pericardio sin alteraciones. Aumento relativo de la aurícula izquierda. Extensa calcificación del anillo de la válvula mitral. Grandes vasos mediastínicos de trayecto normales. La aorta ascendente mide hasta 37 mm de diámetro y el tronco de la arteria pulmonar mide hasta 37 mm de diámetro. Placas ateromatosas calcificadas en la aorta, en toda su extensión, desde su raíz hacia distal y en vasos supra-aórticos. No se observan linfonodos mediastínicos aumentados de tamaño. Leve aumento de tamaño del lóbulo tiroideo izquierdo. Esqueleto torácico sin lesiones traumáticas ni infiltrativas evidentes.
Impresión: Ateromatosis aórtica con compromiso de todos sus segmentos. Signos de valvulopatía mitral. Dilatación del tronco de la arteria pulmonar sugerente de hipertensión pulmonar.